Hallazgos: Árbol traqueo-bronquial principal permeable. Leve enfisema paraseptal apical bilateral, mayor a izquierda. Pulmones sin imágenes de condensación. Nódulo de 4 mm y opacidades nodulares alargadas de hasta 7 mm en segmento apical del lóbulo superior derecho. Áreas de engrosamiento pleural hacia los ápices. No se observa derrame pleural. Corazón de tamaño normal. Pericardio sin alteraciones. Grandes vasos mediastínicos de trayecto y calibre normales. No se observan linfonodos mediastínicos aumentados de tamaño. Linfonodo hiliar derecho de 7 mm. Esqueleto torácico sin lesiones.
Impresión: Leve enfisema pulmonar. Pequeños nódulos pulmonares derechos de naturaleza indeterminada. Linfonodo hiliar derecho aumentado de tamaño, inespecífico.